Informe de TC de tórax
Descripción de hallazgos: Pulmones hipoinsuflados. Árbol traqueo bronquial principal permeable. Atelectasias bibasales, mayor a izquierda. Pequeño nódulo de 4 mm en el segmento anterior de lóbulo superior izquierdo (imagen 119). Leve hidroneumotórax derecho con tubo pleural con extremo distal en la región posterior. Enfisema en las partes blandas de la pared torácica y planos musculares derechos. Leve derrame pleural izquierdo, mayor que en examen previo. Leve derrame pericárdico, de similar cuantía que en estudio previo. Marcapasos en región pectoral izquierda con electrodos en aurícula derecha y ventrículo derecho. Linfonodos mediastínicos de hasta 11 mm en la región paratraqueal inferior izquierda. Linfonodos axilares bilaterales de hasta 17 mm. Vasos mediastínicos de calibre conservado. No se observa lesiones óseas traumáticas ni destructivas.
Impresión: Hidroneumotórax derecho con tubo pleural bien situado. Leve derrame pleural izquierdo, de mayor cuantía que en estudio previo. Resto sin cambios significativos.